INFORME DE TC DE TÓRAX

HALLAZGOS:
Árbol traqueobronquial principal permeable. Pulmones sin imágenes de condensación ni nódulos sospechosos. Bandas atelectásicas subsegmentarias basales. Superficies pleurales y pericardio sin alteraciones. Corazón de tamaño normal. Grandes vasos mediastínicos de trayecto y calibre normales. No se observan linfonodos mediastínicos aumentados de tamaño. Esqueleto torácico sin lesiones traumáticas ni infiltrativas evidentes.

IMPRESIÓN DIAGNÓSTICA:
Examen sin hallazgos significativos.